TC de tórax

Hallazgos:
Árbol traqueo-bronquial principal permeable, leve de tráquea y bronquios principales asociado a engrosamiento de la pared bronquial e impactaciones mucosas. Enfisema paraseptal sustancial y leve centrolobulillar. No se identifican imágenes de condensación. Opacidad nodular focal sólida subpleural en el segmento apical del lóbulo superior derecho de 11 mm (102). Nódulo subpleural de 7 mm (290) en el segmento basal lateral del lóbulo inferior izquierdo. Múltiples nódulos menores a 5 mm, algunos poligonales . Los nódulos descritos no presentan cambios respecto a estudio previo, y no observo nuevos nódulos. Tenue vidrio esmerilado difuso bilateral, de predominio hacia las bases y periferia, sin bronquiolectasias por tracción ni panalización, que no ha variado respecto a estudio previo. Superficies pleurales y pericardio sin alteraciones. Corazón de tamaño normal. Dilatación de la aorta ascendente, mide 41 mm, el resto de los grandes vasos mediastínicos de calibre y trayecto conservado. Placas ateromatosas calcificadas en arco aórtico. No se observan adenopatías mediastínicas. Hemangioma en cuerpo vertebral de T10. No se identifican lesiones óseas infiltrativas evidentes.

Impresión:
Enfisema pulmonar. Signos de enfermedad pulmonar difusa relacionada con hábito tabáquico (neumonía intersticial descamativa). Nódulos pulmonares bilaterales de naturaleza indeterminada, sin cambios. Ateromatosis aórtica. Leve dilatación de aorta ascendente.